TC DE TÓRAX
DESCRIPCIÓN DE HALLAZGOS: Árbol traqueo bronquial principal permeable. Extenso enfisema centro lobulillar difuso, con predominio en ambos ápices. Dos nódulos periféricos de 3 mm, en el segmento basal anterior del lóbulo superior derecho. Pequeños nodulos subpleurales y otros calcificados en el lobulo inferior izquierdo, de aspecto benigno. Banda densa de aspecto cicatricial en el lobulo superior derecho El tronco de arteria pulmonar presenta adecuado calibre. Defecto de llene periférico de la rama izquierda de la arteria pulmonar, con extensión hacia la rama interlobar, rama língular y del segmento basal antero medial del lóbulo inferior izquierdo. Defecto de llene central no oclusivo en la rama segmentaria basal anterior y posterior del lobulo inferior derecho. Cámaras cardiacas de amplitud conservada. Relación ventrículo derecho / ventrículo izquierdo menor a 1. No se observan adenopatías mediastínicas. Aorta de trayecto y calibre habitual.
IMPRESIÓN: Los hallazgos descritos son sugerentes de tromboembolismo pulmonar crónico (por la localización periferica de los trombos). Aquellos de localización central pueden traducir fenómenos embólicos agudos recurrentes. Extenso enfisema centro lobulillar. Pequeños nódulos pulmonares derecho de carácter inespecífico.